INFORME DE TC DE TÓRAX

DESCRIPCIÓN DE HALLAZGOS:
Árbol traqueo-bronquial principal permeable. Pulmones sin imágenes de condensación. Se observan dos nódulos pulmonares en el lóbulo inferior izquierdo en el segmento posterior de 3 y 4 mm (imagen 169, 211). Fino retículo subpleural bilateral de predominio basal, sin panalización. Superficies pleurales y pericardio sin alteraciones. Corazón de tamaño normal. Calcificaciones en arterias coronarias. Vasos mediastínicos de calibre y trayectos normales. Ateromatosis aortica. No se observan linfonodos mediastínicos aumentados de tamaño. Esqueleto torácico sin lesiones traumáticas ni infiltrativas evidentes. Glándula tiroides aumentada de tamaño, con leve extensión hacia el mediastino superior, asociado a la presencia de nódulos bilaterales de hasta 24 mm de diámetro mayor.

IMPRESIÓN:
Pequeños nódulos pulmonares el lóbulo inferior izquierdo, inespecíficos. Signos de enfermedad pulmonar intersticial leve. Bocio multinodular.